Tomografía computada de tórax

Hallazgos:
Árbol tráqueo-bronquial principal permeable. Grandes vasos mediastínicos de trayecto y calibre normal. Calcificaciones aórticas y coronarias. Pulmones bien insuflados, sin imágenes de condensación. Se observan ocho nódulos los mayores de 8 mm en segmento basal anterior de LID y de 7 mm en segmento basal lateral de LII. No se observa derrame pleural. No se observa linfonodos mediastínicos aumentados de tamaño. Corazón de tamaño normal.

Impresión diagnóstica:
Nódulos pulmonares de naturaleza indeterminada que podrían corresponder a implantes secundarios.